Tomografía computada de tórax

Descripción de hallazgos:
Se logra adecuado contraste a nivel de arteria pulmonar y ramas segmentarias. No se observan defectos de llene sugerentes de trombos. Arteria pulmonar a nivel de la bifurcación de calibre normal, mide 24,5 mm. de diámetro a este nivel. Grandes vasos mediastínicos de trayecto y calibre normal, sin áreas de estenosis. La Aorta ascendente mide 21 mm. Y la descendente 17 mm. en sus diámetros mayores. Importante asimetría toráxica con disminución significativa de su diámetro anteroposterior, el cual mide 42 mm. a nivel de la bifurcación del tronco pulmonar. y determina una desviación a izquierda del corazón, improntando el ventrículo derecho a partir de por la porción anterior de la pared toráxica, sin generar estenosis a este nivel. Cámaras cardiacas de tamaño normal, con relación VD/VI menor a 1. Árbol tráqueo-bronquial principal permeable. Pulmones regularmente insuflados, sin imágenes de condensación ni nódulos. Ascenso de ambos hemi diafragmas. No se observa derrame pleural. No se observa linfonodos mediastínicos aumentados de tamaño. Severa escoliosis de convexidad cervi -dorsal derecha y lumbar izquierda. Transformación adiposa de músculos intercostales y dorso lumbares. Dilatación de asas de intestino grueso de hasta 5,5 cm.

Impresión:
Examen negativo para tromboembolismo pulmonar. Importante asimetría torácica con disminución significativa de su diámetro anteroposterior, y desviación a izquierda del corazón, sin áreas de estenosis significativa. Severa escoliosis de convexidad cervi -dorsal derecha y lumbar izquierda